Informe de TC de tórax
Hallazgos: Leve artefacto de movimiento respiratorio, que degrada la calidad del estudio. Árbol traqueobronquial principal permeable. No se observan imágenes de condensación ni nódulos pulmonares sospechosos. No se observa derrame pleural ni neumotórax. No se observa linfonodos mediastínicos ni hiliares mayores de 10 mm. Tejido tímico en el mediastino anterior, sin nódulos, posiblemente hiperplasia. Grandes vasos mediastínicos de calibre normal, la aorta ascendente mide 29 mm y el tronco de la arteria pulmonar 28 mm. Corazón de tamaño normal. Esqueleto óseo torácico sin lesiones destructivas. Imagen focal hipodensa de 9 mm en el segmento VIII hepático, de naturaleza indeterminada.
Impresión diagnóstica: Tomografía computada de tórax sin hallazgos significativos.